TC de tórax
Hallazgos: Árbol tráqueo-bronquial principal permeable. Grandes vasos mediastínicos de trayecto y calibre normal. Pequeñas bulas subpleurales en segmentos apico posterior del LSI ( la mayor de 8 mm), apical del LSD (la mayor de 7 mm), y en el segmento superior del LII ( 5mm). Neumotorax moderado izquierdo. Bandas atelectásicas basales izquierdas. No se observa derrame pleural. No se observa linfonodos mediastínicos aumentados de tamaño. Corazón de tamaño normal.
Impresión: Neumotorax izquierdo moderado. Pequeñas bulas subpleurales bilaterales.